Tomografía computada de tórax
Hallazgos: Traquea y vía aérea principal permeables, de calibre normal. Engrosamiento del intersticio axial peribronco vascular bilateral. Opacidades de relleno alveolar de distribución central, predominantemente en lóbulos superiores. Nódulo pulmonar central de 28 mm. del segmento superior del lóbulo inferior derecho, lobulado. Opacidades en vidrio esmerilado en ambos lóbulos inferiores. Pequeños focos aislados de enfisema pulmonar. Derrame pleural bilateral de moderada cuantía. No se observa neumotórax. Corazón aumentado de tamaño. Stent en la rama descendente anterior de la arteria coronaria izquierda. Dilatación del tronco de la arteria pulmonar (mide 34 mm.) y sus ramas. Aorta ascendente y descendente mide 32 mm. de diámetro. Se observan algunas placas ateromatosas parietales. Adenopatía paratraqueal derecha de 17 mm. Algunas adenopatías calcificadas hiliares y subcarinales.
Impresión: Nódulo pulmonar derecho de aspecto neoplásico asociado a adenopatías mediastínicas. Enfisema pulmonar. Cardiomegalia. Hallazgos compatibles con edema pulmonar cardiogénico. Signos de hipertensión arterial pulmonar.